TC de tórax

Hallazgos:
Tráquea y bronquios principales permeables. En el parénquima pulmonar no se identifica nódulos sospechosos ni masas, tampoco signos de compromiso intersticial. En el mediastino no se encuentran adenopatías, la aorta y la arteria pulmonar se son de calibre normal. Moderada ateromatosis aórtica. Corazón de tamaño normal. No observo derrame pericárdico. No observo derrame pleural.

Impresión:
Estudio sin evidencia de diseminación torácica de primario conocido. Ateromatosis aórtica. INFORME PACIENTE PROTOCOLO SEGÚN RECIST LESIONES TARGET : No Hay LESIONES NO TARGET: No hay. LESIONES NUEVAS : No hay.